Antecedentes: Estudio y etapificación de cáncer de la unión gastro-esofágica. Hallazgos Examen limitado por artefacto de movimiento respiratorio e hipoinsuflación dado condición de la paciente, en este contexto no identifico nódulos pulmonares sólidos mayores de 6 mm en regiones se evaluables de ambos campos pulmonares. Árbol traqueo bronquial principal permeable. Opacidades en vidrio esmerilado y algunas bandas parenquimatosas subpleurales hacia el aspecto posterior de ambos campos pulmonares, posiblemente por hipoinsuflación. Opacidad subpleural calcificada de 5 mm en segmento apicoposterior del LSI, de aspecto cicatricial. No se observan focos de condensación. Atelectasias subsegmentarias bibasales. Derrame pleural derecho leve y laminar izquierdo. Corazón de tamaño normal. Pericardio fino, sin derrame. Calcificaciones en vasos coronarios. Grandes vasos mediastínicos de calibre y trayecto conservado. Placas calcificadas en el arco y aorta descendente. Linfonodos mediastínicos e hiliares menores de 10 mm. Esqueleto torácico sin lesiones agresivas evidentes. Cambios degenerativos en columna dorsal. En segmentos visibles del abdomen se identifica engrosamiento parietal difuso del estómago de aspecto neoplásico, que se extiende hasta pared del tercio distal del esófago torácico, el cual además se aprecia dilatado.
Impresión: Engrosamiento parietal de aspecto neoplásico del estómago con extensión hacia el esófago torácico distal. Leve derrame pleural derecho y laminar izquierdo. Ateromatosis aórtica y coronaria.